INFORME DE TC DE TÓRAX

DESCRIPCIÓN DE HALLAZGOS:
Árbol traqueo-bronquial principal permeable. No se observan imágenes de condensación. Los nódulos pulmonares de los segmentos basales posterior derecho y basal lateral izquierdo conocidos que se controlan no han presentado variaciones, siguen midiendo 4 mm (imágenes 196 y 214). No han aparecido nuevos nódulos sospechosos. Superficies pleurales y pericardio sin alteraciones. Corazón de tamaño normal. Grandes vasos mediastínicos de trayecto y calibre normales. No se observa evidente dilatación de arterias bronquiales. Linfonodos hiliares o mediastínicos de tamaño normal. Esqueleto torácico sin lesiones. Hígado parcialmente visualizado, persiste con disminución difusa de su densidad compatible con esteatosis.

IMPRESIÓN DIAGNÓSTICA:
Pequeños nódulos pulmonares inespecíficos, sin cambios.